Tomografía computada de tórax
Descripción de hallazgos: Árbol traqueo bronquial principal permeable. Derrame pleural bilateral de moderada cuantía. Aumento de grosor del intersticio axial peri bronco vascular y de algunos septos periféricos. Tenues áreas de atenuación en vidrio esmerilado en ambos lóbulos superiores. Imágenes de condensación en los segmentos basales de ambos lóbulos inferiores adyacentes al derrame, de mayor tamaño a derecha Discreto aumento de tamaño de las cámaras cardíacas. No se observa derrame pericárdico.
Impresión diagnóstica: Los hallazgos descritos impresionan corresponder a fenómenos congestivos pulmonares. Focos de condensación en los lobulos inferiores, posiblemente por fenómenos atelectásicos. No es posible sin embargo descartar que correspondan a focos neumónicos, particularmente el del lado derecho que es de mayor tamaño.